Tomografía computada de tórax
Descripción de hallazgos: Árbol tráqueo bronquial principal permeable. Nódulo pulmonares sólidos sin variaciones respecto a examen previo. No se observan nuevos nódulos. Bandas atelectásicas bibasales. Enfisema paraseptal leve en ambos lóbulos superiores. No se observa derrame pleural. Grandes vasos mediastínicos de calibre conservado. El tronco de la arteria pulmonar mide 20 mm, la aorta ascendente 29 mm y la aorta descendente 23 mm. Aorta elongada, con calcificaciones parietales. No se observan linfonodos mediastínicos, hiliares ni parietales aumentados de tamaño. Corazón de tamaño normal. Pericardio sin alteraciones.
Impresión diagnóstica: Nódulos pulmonares sólidos sin cambios respecto a examen previo. Leve enfisema pulmonar. Calcificaciones parietales aórticas.